Informe de TC de tórax
Hallazgos: Pulmones poco insuflados. Ascenso diafragmatico bilateral por severo megacolon. Vía aérea principal permeable. Presencia de secreciones en segmentos bronquiales basales posteriores. Condensaciones basales bilaterales. No se observa derrame pleural ni pericárdico. Corazón de tamaño normal. Grandes vasos del mediastino de calibre normal, permeables. Ateromatosis aórtica. Linfonodos del mediastino de tamaño conservado.
Impresión: Condensaciones basales bilaterales. Ateromatosis aórtica.